Tomografía computada de tórax

Descripción de hallazgos:
Árbol tráqueo-bronquial principal permeable. Grandes vasos mediastínicos de trayecto y calibre normal. Placas calcificadas en las paredes aorticas. Banda atelectasica en el segmento basal anteromedial del lobulo inferior izquierdo. No se observa derrame pleural. No se observa linfonodos mediastínicos aumentados de tamaño. Corazón de tamaño normal. Osificaciones pre y paravertebrales derechas, formando puentes óseos intervertebrales, compatible con hiperostosis esquelética difusa idiopatica (DISH).

Impresión:
Sin evidencias de extension intratoracica de su enfermedad primaria. Ateromatosis calcica aortica. DISH.